TC DE TÓRAX

HALLAZGOS:
Árbol traqueo-bronquial principal permeable. Pulmones adecuadamente insuflados, sin imágenes de condensación ni nódulos pulmonares sospechosos. En el segmento apical del LSI, se aprecia un area de enfisema centrolobulillar focal. Bandas cicatriciales-atelectasicas subsegmentarias en la lingula y en el segmento medial del lóbulo medio. Superficies pleurales y pericardio sin alteraciones. Corazón de tamaño normal. Grandes vasos mediastínicos de trayecto y calibre normales. Ateromatosis parietal calcica aortica. No se observan linfonodos mediastínicos aumentados de tamaño. Esqueleto torácico sin lesiones.

IMPRESIÓN DIAGNÓSTICA:
Control de ca. renal operado, sin signos de diseminación secundaria en el tórax. Ateromatosis calcica aortica.